Tomografía computada de tórax
Hallazgos: Tráquea y bronquios fuentes permeables, con algunas secreciones en el lumen de la tráquea. Opacidades de relleno alveolar en la periferia de la língula, lóbulo superior derecho y lóbulo inferior izquierdo. Engrosamiento septal y del intersticio axial difuso bilateral, asociado a presencia de micronódulos y nódulos pulmonares en relación a los septos. Nódulos pulmonares bilaterales, el mayor de 13 mm en el segmento lateral del lóbulo medio. Derrame pleural laminar derecho y leve a izquierda. No se observa neumotórax. Grandes vasos mediastínicos de calibre conservado. Corazón de tamaño normal. Linfonodos supraclaviculares bilaterales, mediastínicos paratraqueales superiores e inferiores bilaterales, prevasculares, subcarinales, paracardíacos derechos e hiliares bilaterales aumentados de tamaño hasta 20 mm en la región subcarinal.
Impresión: Extenso compromiso intersticial pulmonar bilateral sugerente de linfangitis carcinomatosa. Nódulos pulmonares bilaterales, posiblemente implantes secundarios. Adenopatías supraclaviculares, mediastínicas e hiliares bilaterales. Pequeños focos de relleno alveolar periféricos bilaterales. Derrame pleural laminar derecho y leve a izquierda.